Tomografía computada de tórax
Descripción de hallazgos: Tráquea y bronquios principales permeables. Compromiso pulmonar difuso caracterizado por tenues opacidades reticulares intralobulillares, algunas áreas de vidrio esmerilado, enfisema pulmonar leve y bronquiectasias por tracción, que no han variado respecto a control previo. Corazón y vasos del mediastino de calibre y trayecto normal, existe una leve disminución de tamaño de los ganglios en la región subcarinal, de modo que ya no son visibles adenopatías mediastínicas, hiliares ni supraclaviculares, sólo ganglios de tamaño normal en dichas localizaciones. No hay derrame pleural ni pericárdico. Estructura ósea sin alteraciones significativas.
Impresión diagnóstica: Control de enfermedad pulmonar difusa, estable. Disminución de tamaño de ganglios mediastínicos.